Tomografía computada de tórax

Hallazgos:
Cánula de traqueotomía en posición adecuada. Vía aérea principal permeable. Pulmones hipoinsuflados. Bandas atelectásicas en ambas bases pulmonares. No se observa derrame pleural. Grandes vasos mediastínicos de trayecto y calibre normales. No se observa linfonodos mediastínicos aumentados de tamaño.